Descripción de hallazgos:
Árbol traqueo-bronquial principal permeable. Se observan predominantemente opacidades en vidrio esmerilado difuso bilateral con patrón en mosaico que puede corresponder a atrapamiento aéreo. Se observan además opacidades reticulares periféricas bilaterales principalmente en lóbulos inferiores asociadas a bronquielectasias y bronquiectasias por tracción. No se observa panalización. No ha aumentado las imágenes de fibrosis y no han aparecido otras alteraciones. Superficie pleural y pericardio sin alteraciones. Corazón de tamaño conservado. Calcificaciones de válvula mitral y aórtica. Grandes vasos mediastínicos de calibre y trayecto conservado. Placas calcificadas ateromatosas de pared de arco aórtico y aorta descendente, arteria coronaria izquierda y vasos supraaórticos. Se observan algunos linfonodos mediastínicos levemente aumentados de tamaño en la región pretraqueal inferior derecha, paraaórtico y subaórtico, sin variaciones. Esqueleto torácico sin lesiones traumáticas ni infiltrativas evidentes.

Impresión diagnóstica:
Enfermedad pulmonar intersticial, fibrosa, inconsistente para UIP, sin cambios al comparar con estudio anterior. Considerar en su diagnóstico diferencial neumonitis por hipersensibilidad en etapa crónica. Ateromatosis aorto-coronaria y vasos supraaórticos.